TC de tórax

Hallazgos:
Examen técnicamente adecuado, con buena opacificación de la arteria pulmonar y sus ramas. No se observan defectos de llene en el árbol arterial pulmonar compatibles con trombos. Tronco de la arteria pulmonar de 31 mm de diámetro. Destaca aumento de calibre de las arterias pulmonares en sus ramas principales y segmentarias Corazón aumentado de tamaño a expensas de ambas cámaras cardíacas con rectificación del septo interior ventricular. Destaca reflujo de contraste hacia vena cava inferior y venas suprahepáticas en contexto de insuficiencia cardíaca derecha. no se observa derrame pericárdico Dilatación aneurismática de la aorta en sus porciones ascendente y descendente en de hasta 47 mm de diámetro transverso. Ateromatosis cálcica aórtica Tráquea y bronquios principales permeables. No se visualizan imágenes de condensación ni nódulos pulmonares de aspecto sospechoso tampoco hay derrame pleural. No se observan linfonodos mediastínicos dada aumentado de tamaño. Esqueleto torácico sin lesiones infiltrativas. Cambios degenerativos multisegmentarios.

Impresión diagnóstica:
Examen sin evidencias de tromboembolismo pulmonar. Cardiomegalia global. Signos de hipertensión pulmonar. Dilatación aneurismática de la aorta en su porción ascendente y descendente y ateromatosis cálcica